HALLAZGOS: Lobestomía superior derecho. No se observa alteración a nivel del muñón. Nódulos pulmonares sólidos derechos de hasta 4mm (imagen 126, 147, 152, 186, serie1). Pequeños nódulos sólidos izquierdos de hasta 2mm sin cambios respecto a estudio previo, ( imagen 62, 159, 172, 180, 220, 225, serie1). No se identifica derrame pleural ni neumotórax. Superficies pleurales y pericardio sin alteraciones. Corazón de tamaño normal. Grandes vasos mediastínicos de trayecto y calibre conservados. No se observan adenopatías mediastínicas ni hiliares. Esqueleto torácico sin lesiones traumáticas ni infiltrativas evidentes. Espondilosis multisegmentaria dorsal. Catéter de quimioterapia con reservorio en la región supraclavicular izquierda con extremo distal del catéter proyectado en tronco venoso braquio cefálico izquierdo.
IMPRESIÓN: Lobectomía superior derecha. Pequeños nódulos sólidos bilaterales estables en tamaño.